Hallazgos: Examen técnicamente adecuado, con buena opacificación de la arteria pulmonar y sus ramas. No se observan defectos de llene en el árbol arterial pulmonar compatibles con trombos. El tronco de la arteria pulmonar mide 28 mm de diámetro. Cámaras cardíacas de tamaño conservado, con relación VD/VI menor a 1. Ateromatosis calcificada del arco aórtico. Adenopatía aortopulmonar de 15 mm. (de menor tamaño en relación a examen previo). Superficies pleurales y pericardios sin alteraciones. Arbol traqueo bronquial principal permeable. Extensa panalización de predominio en bases y periferia en ambos campos pulmonares, sin cambios significativos. Ha disminuido el aumento de densidad del parenquima pulmonar en la base izquierda y ha aparecido una zona de mayor densidad subsegmentaria en la base derecha, en el espesor del panal. Esqueleto torácico sin lesiones evidente.
Impresión: Examen sin evidencias de tromboembolismo pulmonar. Fibrosis pulmonar tipo UIP, sin cambios significativos. Opacidad subsegmentaria en el lobulo inferior derecho posiblemente en relación a cuadro inflamatoio intercurrente.